Informe de TC de tórax

Descripción de hallazgos:
Árbol tráqueo-bronquial principal permeable. Pulmones bien insuflados, sin imágenes de condensación ni nodulos sospechosos. No se observa derrame pleural. No se observa linfonodos mediastínicos aumentados de tamaño. Corazón de tamaño normal. Calcificaciones en arterias coronarias. Grandes vasos mediastínicos de trayecto y calibre normal. Placas de ateroma con algunas calcificaciones en aorta. Cambios degenerativos de la columna vertebral dorsal.

Impresión diagnóstica:
Sin evidencia de diseminación toracica. Ateromatosis aórtica y coronaria.